TOMOGRAFÍA COMPUTADA DE TÓRAX

DESCRIPCIÓN DE HALLAZGOS:
Tráquea permeable. Tubo traqueal a 32 mm de la carina. Secreciones en el lumen de la tráquea, con ocupación casi completa del lumen del bronquio lobar inferior izquierdo. Foco de condensación y atelectasia que compromete los segmentos basales posterior, lateral y anterior del lóbulo inferior derecho. Atelectasia parcial del lóbulo inferior izquierdo. No se identifica nódulos pulmonares de aspecto sospechoso. No se observa derrame pleural. Grandes vasos mediastínicos de calibre conservado. Calcificaciones parietales aórticas. Corazón de tamaño normal. No se observa derrame pericárdico. Calcificaciones coronarias. Pequeña adenopatía paratraqueal superior derecha de 11 mm. Sonda enteral avanzada a abdomen. Catéter central yugular izquierdo con extremo distal en vena innominada. Fracturas de los arcos costales 7º, 8º, 9º y 10º anteriores derechos, con signos de consolidación en evolución y algunas secuelas traumáticas de arcos costales anteriores derechos.

IMPRESIÓN:
Foco de condensación del lóbulo inferior derecho, con signos de obstrucción bronquial por secreciones. Considerar origen aspirativo. Ateromatosis aortocoronaria. Fracturas costales derechas.